Descripción de hallazgos:
Árbol traqueo-bronquial principal permeable. No se observa imágenes de condensación ni nódulos mayores de 4 mm. Tenues áreas de opacidad en vidrio esmerilado difuso, inespecíficas. Opacidades atelectásicas en LM. Leve enfisema centrolobulillar y paraseptal, de predominio en lóbulos superiores. Superficies pleurales y pericardio sin alteraciones. Corazón de tamaño normal. Grandes vasos mediastínicos de trayecto y calibre normales. Placas de ateroma en raíz aórtica, aorta descendente y en arteria subclavia izquierda. No se observa linfonodos mediastínicos aumentados de tamaño. Esqueleto torácico sin lesiones traumáticas ni infiltrativas evidentes.

Impresión:
Leve enfisema pulmonar. Ateromatosis aórtica y de vasos supraaórticos.